Descripción de hallazgos: Árbol traqueo-bronquial principal permeable. Atelectasia completa del lóbulo superior derecho, con bronquiectasias y calcificaciones. Banda pleuro-pulmonar del lóbulo medio, con calcificaciones, de aspecto crónico. Atelectasias subsegmentarias bibasales. No se observa imágenes de condensación ni nódulos de aspecto sospechoso. Tenue patrón de atenuación en mosaico pulmonar bilateral. No se observa derrame pleural. Pericardio fino. Corazón de tamaño y levemente aumentado, por crecimiento de cámaras derechas. Grandes vasos mediastínicos de trayecto conservado. El tronco de la arteria pulmonar mide 33 mm en su eje transverso. No se observa trombos de aspecto agudo ni crónico en las ramas principales de la arteria pulmonar. Ateromatosis aortocoronaria y de los vasos supraaorticos. No se observa linfonodos mediastínicos aumentadas de tamaño. Linfonodos paratraqueales inferiores e hiliares derechos calcificados. No se observa lesiones óseas traumáticas ni infiltrativas En las imágenes del abdomen superior se identifica calcificación de 12 mm relación el lecho vesicular. Leve dilatación de la vía biliar extrahepática hasta 10 mm. El hígado está disminuido de tamaño, de bordes algo romos, sumamente nodular.
Impresión: Atelectasia cicatricial del lóbulo superior derecho y bandas-pleuro pulmonares del lóbulo medio, de aspecto secuelar post tuberculoso. Signos de hipertensión pulmonar. Sin evidencia de tromboembolismo pulmonar. Ateromatosis aortocoronaria. Calcificación en el lecho vesicular, que puede corresponder a colelitiasis o a vesícula en porcelana. Algunos signos de daño hepático crónico.